Tomografía computada de tórax
Hallazgos: La colección del hemitórax inferior izquierdo ha disminuido de tamaño, alcanzando actualmente 33 x 24 x 20 mm. (En estudio previo 60 x 60 x 24 mm). presenta un catéter percutáneo multi propósito, que ingresa por vía intercostal. Cabe consignar que en este estudio se demuestra comunicación con paso de medio de contraste desde aspecto superolateral izquierdo de la esofagoyeyuno anastomosis, hacia la colección descrita. No se observan nuevas colecciones. Derrame pleural bilateral de escasa cuantía sin cambios. Tráquea y bronquios principales permeables, pulmones poco insuflados cicatriz retráctil en el aspecto anterior del campo pulmonar derecho hacia el lóbulo superior, escaso enfisema pulmonar asociado a mínimo compromiso intersticial inespecífico. Aorta torácica y arteria pulmonar de calibre normales. Moderada calcificación aórtica y coronaria. Vía venosa derecha con extremo distal en vena cava superior. Significativa elevación del hemi diafragma derecho.
Impresión: Significativa disminución de tamaño de colección en hemitórax inferior izquierdo, la cual presenta una comunicación visible con un trayecto fistuloso originado en el aspecto lateral izquierdo de la anastomosis. Leve derrame pleural estable Elevación de hemidiafragma derecho.